HALLAZGOS:
Árbol traqueo-bronquial principal permeable. Tubo traqueal con extremo distal a 46 mm de la carina, con escasas secreciones en la tráquea. No se observan focos de condensación ni nódulos de carácter sospechoso. Derrame pleural bilateral, moderado a derecha y severo izquierda, que determinan atelectasias pasivas de los segmentos basales de ambos lóbulos inferiores, segmento posterior del LSD, segmento inferior de la língula y segmento apico-posterior del LSI. No se observa derrame pericárdico ni neumotórax. Corazón de tamaño normal. Grandes vasos mediastínicos de calibre y trayecto normales. Adenopatía paratraqueal superior derecha. Esqueleto torácico sin lesiones traumáticas ni infiltrativas evidentes. Enfisema de las partes blandas en el espacio pre-tiroideo, disecando entre la glándula y los músculos pre-tiroideos a derecha, el cual se extiende hasta el polo inferior del lóbulo derecho, sin compromiso del mediastino. Severa ascitis.

IMPRESIÓN DIAGNÓSTICA:
Enfisema las partes blandas del espacio pre-tiroideo, sin compromiso del mediastino. Derrame pleural bilateral, moderado a derecha y severo a izquierda. Adenopatía paratraqueal superior derecha. Severa ascitis.